INFORME DE TC DE TÓRAX
HALLAZGOS: Árbol tráqueo-bronquial principal permeable. Grandes vasos mediastínicos de trayecto y calibre normal. Aorta ascendente mide 34 mm, descendente 28 mm y tronco de arteria pulmonar 25 mm. Ateromatosis cálcica de cayado aortico y coronarias. Pulmones bien insuflados, sin imágenes de condensación ni nódulos. No se observa derrame pleural. No se observa linfonodos mediastínicos aumentados de tamaño. Corazón aumentado de tamaño. Marcapasos en hemitórax izquierdo, con sondas de estimulación en aurícula derecha y ventrículo derecho.
IMPRESIÓN: No hay evidencias de toxicidad de amiodarona en el tórax. Cardiomegalia.